Hallazgos:
Vía aérea principal permeable. Calcificación difusa de las paredes bronquiales. Se han resuelto los focos de condensación del lóbulo superior derecho y del lóbulo medio y los focos de vidrio esmerilado parcheados bilaterales. Leve retículo subpleural bilateral, con escasas bronquiolectasias por tracción, de predominio a derecha y leve engrosamiento septal. No se observa nódulos pulmonares de carácter sospechoso. No se identifica derrame pleural. Grandes vasos mediastínicos de calibre normal. Calcificaciones parietales aórticas. Corazón de tamaño normal. Mínimo derrame pericárdico. Linfonodos mediastínicos paratraqueales superiores derechos e inferiores bilaterales, prevasculares y paracardíacos derechos levemente aumentados de tamaño, aunque de menor tamaño que en examen previo. Pequeñas adenopatías axilares derechas, también más pequeñas. Leve dilatación del esófago torácico, con contenido de retención. Pequeñas calcificaciones mamarias bilaterales. Acuñamiento esclerosis del cuerpo vertebral T8, no presente en examen previo.

Impresión:
Resolución del compromiso inflamatorio pulmonar bilateral. Signos de enfermedad pulmonar difusa con mínima fibrosis, posiblemente en contexto de colagenopatía. Leve derrame pericárdico. Ateromatosis aórtica. Disminución de tamaño de las adenopatías mediastínicas y axilares derechas. Aparición de acuñamiento vertebral dorsal medio. Dilatación esofágica.